TC de tórax

Hallazgos:
Arbol traqueobronquial permeble. Condensación de base pleural en el segmento apicoposterior del LSI. Opacidades en vidrio esmerilado asociadas a bronquietasias de distribución subpleural asociadas en algunos sectores con opacidades en árbol en brote, en las mitades superiores de ambos hemotórax. Múltiples nódulos calcificados bilaterales con diámetro máximo de 3 mm. No se observa derrame pleural. Grandes vasos mediastínicos de calibre normal. Calcificaciones parietales aórticas , en la coronaria izquierda y del tronco braquiocefálico. Corazón de tamaño normal. Pericardio mínimamente engrosado. 2 linfonodos pretraqueales inferiores derechos de tamaño aumentado, de 10 y 14 mm de diámetro en el eje menor. 3 infonodos subcarinales de tamaño aumentado, con diámetro de hasta 12 mm. Litiasis renal izquierda.

Impresión:
Condensación del lóbulo superior izquierdo asociado a extensas opacidades en árbol en brote y bronquiectasias , sugerente de neumonía asociada a bronquiolitis infecciosa, eventualmente controlar. Los linfonodos aumentado de tamaño pueden ser reactivos. Ateromatosis cálcica coronaria, aórtica y del tronco braquiocefálico.